Hallazgos: Árbol traqueobronquial principal permeable. Pulmones adecuadamente insuflados. Nódulo pulmonar sólido de 16 mm de diámetro, de bordes bien definidos en el segmento lateral del lóbulo medio, en estrecha relación con la cisura tiene una atenuación promedio de 9UH mide 16 mm de diámetro mayor y medía 7 mm No se identifican otros nódulos. No se identifica derrame pleural ni pericárdico. Grandes vasos mediastínicos de trayecto y calibre normales, con algunas placas ateromatosas en el arco aórtico. No se identifican adenopatías mediastínicas ni hiliares. Corazón de tamaño normal con algunas calcificaciones coronarias. El estudio con ventana ósea no muestra lesiones traumáticas ni destructivas.
Impresión: Control de tumor renal izquierdo operado. Nódulo pulmonar derecho de mayor tamaño que en el estudio anterior Ateromatosis aortocoronaria.